Informe de TC de tórax
Hallazgos: Tráquea y bronquios principales permeables. No se observa imágenes de condensación ni nódulos sospechosos. No se observa derrame pleural ni neumotórax. Aorta torácica y tronco de la arteria pulmonar permeables y de calibre normal. Cámaras cardíacas de tamaño normal. No se observa linfonodos mediastínicos mayores de 10 mm.
Impresión diagnóstica: Examen sin hallazgos sugerentes de diseminación secundaria en el tórax.